TC de tórax
Hallazgos: Vía aérea principal permeable. Pequeñas opacidades nodulares aisladas bilaterales, algo mayores a izquierda, posiblemente traducen compromiso inflamatorio infeccioso. No hay focos de condensación. No se observa derrame pleural. Mínimo derrame pericárdico. Corazón de tamaño normal. Grandes vasos del mediastino de calibre normal. Ateromatosis aórtica. Linfonodos del mediastino de tamaño normal. Esqueleto torácico sin lesiones infiltrativas. Hernia hiatal.
Impresión diagnóstica: Escasas opacidades nodulares en el lado bilaterales, pueden estar en contexto inflamatorio o infeccioso. Ateromatosis aórtica. Hernia hiatal.